TC DE TÓRAX

DESCRIPCIÓN DE HALLAZGOS:
Arbol traqueobronquial principal permeable. Enfisema pulmonar de carácter leve, distribución centrolobulillar y predominio en lóbulos superiores. Se observan dos nódulos pulmonares planos en el lóbulo medio, uno de 8 mm y otro de 5 mm, al menos de uno de estos fue descrito en el estudio previo, si bien no es evidente en las imágenes disponibles en la placa-resumen. No observo adenopatías mediastínicas. No observo derrame pleural. Calcificaciones ateromatosas en la aorta y las arterias coronarias. No hay derrame pericárdico. Calcificaciones en el anillo valvular mitral.

IMPRESIÓN DIAGNÓSTICA:
Control de Ca de vejiga tratatado, dos nódulos pulmonares en el lóbulo medio, al menos uno de ellos fue descrito en el estudio previo y aparentemente no presentaría variaciones significativas. Ateromatosis aorto-coronaria.